Informe de TC de tórax

Hallazgos:
Árbol traqueo bronquial principal permeable. Pulmones adecuadamente insuflados, sin imágenes de condensación. Micronódulos pulmonares aislados, en número no mayor de 5. Se observa pequeña banda atelectásica en lingula. Superficies pleurales sin alteraciones, sin imágenes nodulares asociadas. Corazón de tamaño normal. Grandes vasos mediastínicos de trayecto conservado. Diámetro del tronco de arteria pulmonar 31 mm. La relación arteria pulmonar - aorta es menor de 1. Aorta con calcificaciones parietales. No se observan linfonodos mediastínicos aumentados de tamaño. No se observa lesiones traumáticas ni infiltrativas en esqueleto torácico. Clips quirúrgicos en lecho vesicular.

Impresión:
Dilatación leve de arteria pulmonar. Examen sin otros hallazgos significativos.